TC de tórax
Descripción de hallazgos: Examen técnicamente adecuado, con buena opacificación de la arteria pulmonar y sus ramas. No se observan defectos de llene en el árbol arterial pulmonar compatibles con trombos. Tronco de la arteria pulmonar de 27 mm de diámetro. Cámaras cardiacas de tamaño conservado, con relación VD/VI < 1. No se identifica derrame pericárdico. Grandes vasos mediastínicos de calibre normal. Ateromatosis aórtica. No se observan linfonodos mediastínicos aumentados de tamaño. No se observa derrame pleural ni neumotórax. Árbol traqueo-bronquial principal permeable, con leve engrosamiento parietal bronquial difuso. Pulmones hipoinsuflados, sin nódulos sospechosos evidentes ni imágenes de condensación. Tenues opacidades en vidrio esmerilado difusas y opacidades intersticiales periféricas de predominio a izquierda. Atelectasias subsegmentarias de las porciones declives de ambos lóbulos inferiores. Trazas de enfisema centroacinar bilateral. Esqueleto torácico sin lesiones traumáticas ni infiltrativas evidentes.
Impresión: Examen sin evidencias de tromboembolismo pulmonar. Opacidades pulmonares bilaterales que pueden estar en contexto de cambios post infección por COVID. Trazas de enfisema pulmonar bilateral.